Informe de TC de tórax
Hallazgos: Tráquea y bronquios principales permeables. Con respecto a estudio previo ya no es visible el tapón mucoso del bronquio derecho y se ha reexpendido parcialmente el campo pulmonar derecho. Persiste una colección hidroaérea, aunque de mayor tamaño en la cavidad pleural derecha, que presenta burbujas no dependientes indicando contenido espeso. Hay un lóculo no comunicado anterosuperior, de contenido hidroaéreo, de 8 cm. Derrame pleural izquierdo de moderada cuantía, que no ha variado significativamente. Prótesis de unión gastroesofágica con una pequeña colección hidroaérea adyacente, que no ha variado en forma significativa. Tejido adiposo mediastínico no muestra alteraciones difusas. Pulmones regularmente insuflados. Han aparecido múltiples opacidades peribronquiales de relleno alveolar, especialmente en el campo pulmonar izquierdo, con aspecto de bronconeumonia que no eran evidentes en estudio previo. Vía venosa central subclavia izquierda, con extremo distal en vena cava superior. Vía venosa yugular derecha con extremo distal en vena cava superior. Drenaje percutáneo intecostal derecho, con extremo distal dirigido a la cavidad pleural derecha.
Impresión diagnóstica: Control de prótesis de unión gastroesofágica que muestra disminución del derrame pleural derecho. Reexpansión del pulmón derecho, con resolución de imagen de tampón mucoso. Han aparecido múltiples opacidades con aspecto de bronconeumonia en el campo izquierdo. Persiste derrame izquierdo.